TOMOGRAFÍA COMPUTADA DE TÓRAX

HALLAZGOS:
Árbol traqueo bronquial principal permeable. Parénquima pulmonar sin imágenes de condensación. Nódulo calcificado de 3 mm de diámetro en el segmento basal lateral derecho. Grandes vasos mediastínicos de trayecto y calibre conservado. Placas de ateroma parietales en la aorta descendente y origen de arteria subclavia izquierda. No se observan linfonodos aumentados de tamaño en el mediastino. Corazón de tamaño normal. Superficies pleurales y pericárdica sin alteraciones. No se observa derrame pleural. Esqueleto torácico sin lesiones.

IMPRESIÓN:
Examen sin hallazgos significativos.